Hallazgos:
Traquea y bronquios permeables, de calibre conservado. Parénquima pulmonar de estructura normal. Condensación periférica en el segmento lingular inferior con el signos del halo reverso ( o atolón). Nódulos pulmonares pequeños bilaterales, el mayor de ellos ubicado en el segmento basal lateral del lóbulo inferior izquierdo de 6 mm. Bandas atelectásicas basales. No se observa derrame pleural. Grandes vasos mediastínicos de trayecto y calibre conservado. El tronco de la arteria pulmonar mide 21 mm. Corazón de tamaño normal. Pericardio sin alteraciones. Linfonodos hiliares y mediastínicos de tamaño normal. Glándula tiroides aumentada de volumen y con calcificaciones en el lóbulo izquierdo.

Impresión:
Foco de condensación en la língula que puede corresponder a un infarto. Nódulos pulmonares bilaterales de naturaleza indeterminada.